INFORME DE TC DE TÓRAX

HALLAZGOS:
Árbol traqueo-bronquial principal permeable. Pulmones adecuadamente insuflados, sin imágenes de condensación. Ha aparecido una opacidad nodular alargada con densidad en vidrio esmerilado, de 9 mm en segmento lingular inferior. Pequeña lesión quística basal lateral derecha de 8mm. Superficies pleurales y pericardio sin alteraciones. Corazón de tamaño normal. Grandes vasos mediastínicos de trayecto y calibre normales. El tronco de la arteria pulmonar mide 17mm. Placas aorticas calcificadas marginales. Han disminuido de tamaño los linfonodos hiliares y mediastínicos; el mayor de ellos, en situación subcarinal, que antes media 23 mm de diámetro menor, actualmente mide 9 mm. Esqueleto torácico sin lesiones de aspecto agresivo, con algunas imágenes escleróticas en cuerpos vertebrales dorsales compatibles con focos de enostosis. Pequeños nódulos calcificados de hasta 13 mm en tejido celular subcutáneo de región pectoral inferior derecha.

IMPRESIÓN DIAGNÓSTICA:
Disminución de tamaño de adenopatías mediastínicas Opacidad nodular lingular de naturaleza indeterminada, con mayor probabilidad un hallazgo benigno. Ateromatosis aórtica.